TOMOGRAFÍA COMPUTADA DE TÓRAX

DESCRIPCIÓN DE HALLAZGOS:
Traquea y bronquios permeables, de calibre normal. No se observan focos de condensación ni nódulos mayores de 3 mm. Bandas atelectásicas subsegmentarias basales posteriores. Superficies pleurales normales, sin derrame. Aorta torácica de calibre conservado. Arteria pulmonar aumentada de calibre, mide 35 mm en el tronco.. También se observan arterias segmentarias de mayor calibre que lo habitual. Corazón de tamaño normal. No se observan adenopatías hiliares o mediastínicas. No se identifican lesiones óseas.

IMPRESIÓN:
No se observan hallazgos de daño pulmonar crónico. Aumento de calibre de la arteria pulmonar sospechoso de hipertensión pulmonar.